Hallazgos:
Arbol traqueobronquial principal permeable. Pulmones bien insuflados. No se observan focos de condensación. Pequeñas badas atelectasias subsegmentarias en lóbulos inferiores. Persiste pequeño nódulo paracisural derecho de 3 mm y nódulo sólido de 5 mm ubicado en segmento lateral del lóbulo medio, sin cambios. Superficies pleurales y pericardio sin alteraciones. Grandes vasos mediastínicos de calibre normal. Catéter con reservorio de quimioterapia en pared torácica anterior izquierda con catéter con extremo en vena cava superior. Corazón de tamaño normal. Linfonodos mediastínicos e hiliares de tamaño normal.

Impresión:
Control de nódulos pulmonares sin variaciones significativas. Pequeñas bandas atelectásicas subsegmentarias bibasales.